Descripción de hallazgos: Árbol traqueo-bronquial principal permeable. Pulmones adecuadamente insuflados, sin imágenes de condensación ni nódulos sospechosos. Extensas opacidades en vidrio esmerilado con escaso engrosamiento septal bilateral, de predominio periférico, mayor en ambas bases, que afecta entre 30-40% del volumen pulmonar total. Opacidades irregulares subpleurales bibasales, asociadas a algunas bronquiectasias por tracción, sin imágenes de panalización. Enfisema paraseptal y centroacinar leves, de predominio en lóbulos superiores. Superficies pleurales y pericardio sin alteraciones. Corazón de tamaño normal. Calcificación en arterias coronarias. Grandes vasos mediastínicos de trayecto y calibre normales. Calcificaciones parietales aórticas y de vasos supraaórticos. No se observan linfonodos mediastínicos ni axilares aumentados de tamaño. Pequeña hernia hiatal. Esqueleto torácico sin lesiones infiltrativas. Fractura del 3er y 4to arcos costales anteriores izquierdos, consolidadas. Nódulo tiroideo derecho hipodenso de 11 mm. Signos de daño hepático crónico.
Impresión: Hallazgos tomográficos altamente sospechosos de neumonía por COVID-19. Enfisema pulmonar leve asociado algunos signos de fibrosis. Ateromatosis aortocoronaria y de vasos supraaórticos. Nódulo tiroideo derecho.